Informe de TC de tórax

Hallazgos:
Grandes vasos mediastínicos permeables, de trayecto y calibre normal. Corazón de tamaño normal. No se observa derrame pericardico. No se observan adenopatías mediastinicas. Árbol tráqueo-bronquial principal permeable. Pulmones bien insuflados sin imágenes de condensación. Fina banda atelectasica en el segmento anterior del lobulo superior derecho. Densidad lineal de aspecto residual en el segmento basal posterior del lobulo inferior izquierdo. No se observa derrame pleural. Cateter de quimioterapia con extremo en vena cava superior.

Impresión diagnóstica:
Examen sin hallazgos sugerentes de diseminación intratoracica de su enfermedad de base.